Informe de TC de tórax
Hallazgos: Vía aérea principal permeable. Leve disminución de tamaño de los focos de condensación de los lóbulos inferiores y del lóbulo medio. La extensión del resto del compromiso pulmonar es similar, actualmente casi completamente condensante lo que antes correspondía a “empedrado”, con mínimo vidrio esmerilado. No han aparecido otros focos de relleno alveolar. Grandes vasos mediastínicos con leve dilatación de la arteria pulmonar, mide 31 mm. No se observa derrame pleural. Corazón de tamaño normal. No se observa derrame pericárdico. Linfonodos mediastínicos de tamaño normal. Sin lesiones óseas.